Tomografía computada de tórax
Hallazgos: Árbol traqueobronquial principal permeable. Se observan múltiples bronquiectasias quísticas y varicosas, de pared engrosada, que compromete todos los segmentos, de mayor compromiso hacia los superiores. Hacia los segmentos inferiores se identifica áreas de árbol en brote e impactación mucosa de bronquios de mayor calibre. Condensación perihiliar izquierda que compromete el segmento apical del lóbulo inferior izquierdo principalmente y que se extiende en relación a bronquiectasias, compatibles con condensación neumónica. Ambos pulmones presentan además un patrón de atenuación en mosaico, compatible con bronquiolitis. Grandes vasos mediastínicos y corazon sin alteraciones. Se observan linfonodos mediastínicos perihiliares bilaterales aumentados de tamaño. No se observa derrame pleural.
Impresión diagnóstica: Bronquiectasias, asociado a patologia de via aerea pequeña. Condensacion en lobulo inferior izquierdo, de aspecto neumonico.Linfoadenopatias inespecificas.